TC de tórax
Hallazgos: Árbol traqueo-bronquial principal permeable. Sin imágenes de condensación ni nódulos pulmonares. Mínimo enfisema centrolobulillar. Superficies pleural y pericárdica sin alteraciones. Corazón de tamaño normal. Grandes vasos mediastínicos de calibre y trayecto normales. Adenopatías sub-aórtica de 10 mm. No se observan otros linfonodos mediastínicos aumentados de tamaño. Esqueleto torácico sin lesiones destructivas ni infiltrativas.
Impresión diagnóstica: Ganglio mediastínico levemente aumentado de tamaño.